Informe de TC de tórax
Hallazgos: Se logra adecuada opacificación de arteria pulmonar y sus ramas lobares principales, no identificando defectos de llene sugerentes de trombo. Tronco de la arteria pulmonar en límite normal alto. Cámaras cardiacas de tamaño normal. Relación VD VI menor a 1. Tráquea y bronquios fuentes permeables. Grandes vasos mediastínicos de calibre y trayecto conservado. Parénquima pulmonar bien insuflado destacando condensación del segmento inferior de la língula y segmento apicoposterior del LSI asociado a focos de condensación más pequeños en segmento lateral y medial del lóbulo medio, segmento anterior del LSD y segmento superior del lóbulo inferior izquierdo asociadas a algunas imágenes en árbol en brote en parénquima adyacente. Además se observan bronquiectasias del LSD. Linfonodos mediastínicos aumentados de tamaño en ventana aorto pulmonar de hasta 1.2cm., el mayor de ellos y subcarinales, de carácter probablemente reactivo. Corazón de tamaño conservado.
Impresión: Examen sin hallazgos de TEP actual evidente. Los hallazgos descritos a nivel del parenquima pulmonar son compatibles con neumonía multifocal.